Informe de TC de tórax
Descripción de hallazgos: Aorta ascendente, arco aórtico y aorta descendente permeables, de trayecto y calibre normales. Ateromatosis cálcica aórtica. Los diámetros de la aorta son los siguientes: - Plano valvular aórtico: 24 mm. - Porción sinusal: 32 mm. - Unión sino-tubular: 28 mm - Aorta ascendente: 33 mm. - Arco aórtico transverso: 25 mm. - Aorta descendente: 25 mm. No se observan defectos de llene en el árbol arterial pulmonar compatibles con trombos. Tronco de la arteria pulmonar de 19 mm de diámetro. Relación VD/VI cercana a 1. Leve aumento de tamaño de cavidades cardiacos derechas. No se observa derrame pericárdico. No se observan linfonodos mediastínicos aumentados de tamaño. No se observa derrame pleural. Árbol traqueo-bronquial principal permeable. Pulmones adecuadamente insuflados, sin imágenes de condensación. Esqueleto torácico sin alteraciones significativas.
Impresión: Ateromatosis cálcica aórtica. Leve aumento de tamaño de cavidades cardiacas derechas